TC de tórax

Hallazgos:
Tráquea y bronquios permeables. No se observan focos de condensación o nódulos sospechosos. Leve aumento de atenuación en vidrio esmerilado y retículo cortical bilateral, sin evidentes hallazgos de fibrosis. Algunas calcificaciones pulmonares periféricas, mayor a derecha. Superficies pleurales normales. Aorta torácica y arteria pulmonar de calibre conservado. Corazón de tamaño normal. Linfonodos hiliares y mediastínicos sin alteraciones. Estructura ósea sin lesiones destructivas o infiltrativas.

Impresión:
Examen sin hallazgos sugerentes de diseminación en el tórax. Leve retículo y vidrio esmerilado bilateral inespecífico.